TC de tórax
Hallazgos: Examen técnicamente adecuado, con buena opacificación de la arteria pulmonar y sus ramas. No se observan defectos de llene en el árbol arterial pulmonar compatibles con trombos. Tronco de la arteria pulmonar de 25 mm de diámetro. Cámaras cardiacas de tamaño conservado, con relación VD/VI < 1. Grandes vasos mediastínicos sin alteraciones. No se observan linfonodos mediastínicos aumentados de tamaño. Superficies pleurales y pericardio sin alteraciones. Árbol traqueo-bronquial principal permeable. Engrosamiento de paredes bronquiales. Áreas parchadas de opacidad en vidrio esmerilado con algunos focos de relleno alveolar en lóbulo inferior derecho y língula. Atelectasias subsegmentarias bibasales. Esqueleto torácico sin lesiones traumáticas ni infiltrativas evidentes.
Impresión: Examen sin evidencias de tromboembolismo pulmonar. Áreas parchadas de opacidad en vidrio esmerilado en lóbulo inferior derecho y língula, con algunos focos de relleno alveolar, posiblemente de origen inflamatorio-infeccioso.